TOMOGRAFÍA COMPUTADA DE TÓRAX
DESCRIPCIÓN DE HALLAZGOS: No se observan defectos de llene en la vasculatura pulmonar compatibles con trombos. Tronco de la arteria pulmonar de 26 mm de diámetro. Cámaras cardíacas de tamaño conservado, con relación VD/VI < 1. Grandes vasos mediastínicos sin alteraciones. No se observan adenopatías mediastínicas. Derrame pleural bilateral laminar. Pericardio fino, sin derrame. Atelectasia en ambas bases pulmonares. Opacidad nodular cavitada, con nivel hidroaéreo y marginada por vidrio esmerilado, que ha disminuido su componente aéreo. Fractura del quinto arco costal derecho en su aspecto anterior, sin cambios.
IMPRESIÓN DIAGNÓSTICA: Estudio sin evidencia tromboembolismo pulmonar. Pequeña opacidad pulmonar cavitada con nivel hidroaéreo, que dado su evolución puede corresponder un foco contuso.